Descripción de hallazgos:
Vía aérea principal permeable, secreciones en el lumen de la tráquea. Derrame pleural bilateral moderado, con densidad de agua y sin signos de loculación. Atelectasia completa de los lóbulos inferiores. Ascenso de la cúpula diafragmática derecha. Enfisema pulmonar paraseptal sustancial y centrolobulillar leve. Colección aérea extrapleural apical y medial derecha, marginada por algunas imágenes hiperdensas, puede corresponder a neumotórax loculado antiguo o a bula. Catéter central periférico derecho con extremo distal en aurícula derecha. La arteria pulmonar mide 30 mm. Calcificaciones parietales aórticas. Drenaje venoso pulmonar anómalo parcial de vena pulmonar superior izquierda a vena innominada. Corazón con discreta dilatación de cavidades derechas. No se observa derrame pericárdico. Calcificaciones en arterias coronarias. No se observan linfonodos mayores de 10 mm. Aplastamiento del cuerpo vertebral T12, con retropulsión del muro posterior vertebral que disminuye en al menos un 50% del diámetro anteroposterior del canal raquídeo. Sin lesiones óseas de carácter agresivo. Secuela de fractura del tercio medio de la clavícula derecha y de arcos costales anteriores derechos. Moderada ascitis.

Impresión:
Derrame pleural bilateral moderado. Atelectasia de lóbulos inferiores. Enfisema pulmonar. Ateromatosis aortocoronaria. Drenaje venoso pulmonar anómalo parcial izquierdo a vena innominada. Moderada ascitis. Fractura de T12.